TOMOGRAFÍA COMPUTADA DE TÓRAX

HALLAZGOS:
Árbol tráqueo-bronquial principal permeable. Grandes vasos mediastínicos de trayecto y calibre normal. Pulmones bien insuflados, sin focos de condensación. Nódulo de 5 mm en el plano de la cisura menor. No se observa derrame pleural. No se observa linfonodos mediastínicos aumentados de tamaño. Corazón de tamaño normal. Grandes vasos mediastínicos permeables, de calibre conservado.

IMPRESIÓN DIAGNÓSTICA:
Nódulo pulmonar derecho de naturaleza indeterminada. Puede corresponder a un linfonodo intrapulmonar. Se sugiere control